TC de tórax
Hallazgos: Corazón y vasos del mediastino de características tomográficas conservadas. Leve derrame pleural izquierdo, no hay derrame pericárdico. La traquea y los bronquios principales son permeables. Pulmones poco expandidos, opacidad periférica, aparentemente extrapulmonar, en relación a lóbulo superior izquierdo, que mide 48 x 28 mm, presenta burbujas de gas distribuidas en su interior y se encuentra adyacente a fracturas costales. Condensación atelectásicas de ambos lóbulos inferiores. Vía venosa central supraclavia derecha, con extremo distal en vena cava superior.
Impresión: Colección extrapulmonar en las partes blandas de la pared torácica superior izquierda, cuyo aspecto y ubicación adyacente a fracturas costales, sugieren un hematoma posiblemente sobreinfectado. Leve derrame pleural bilateral. Condensación de tipo atelectásica bibasal.